Descripción de hallazgos: Tráquea y bronquios principales permeables. En los bronquios basales del lóbulo inferior derecho se observa material endobronquial hiperdenso asociado a dilatación cilíndrica leve, impactación mucosa de los bronquios segmentarios y subsegmentarios, y marcado atrapamiento aéreo lobar en la adquisición espirativa. No hay derrame pleural ni pericárdico. Corazón de tamaño normal. Vasos del mediastino de calibre y trayecto normales. Acuñamiento osteoporótico de varias vértebras dorsales.
Impresión: Bronquiectasias cilíndricas del lóbulo inferior derecho asociadas a contenido hiperdenso endobronquial, sugerentes de residuos de medio de contraste asociado a impactación mucosa. Significativo atrapamiento aéreo en expiración de este lóbulo.